Tomografía computada de tórax

Antecedentes:
Cáncer de recto. Se cuenta con examen de abril de 2018.

Hallazgos:
Vía aérea principal permeable, con algunas secreciones en la tráquea. No se observa focos de condensación ni nódulos pulmonares de carácter sospechoso. Enfisema pulmonar paraseptal y centroacinar, con bulas apicales bilaterales, las mayores a derecha de hasta 5,7 cm. Superficie pleural lisa, sin derrame. Grandes vasos mediastínicos permeables y de calibre normal. Reservorio subcutáneo pectoral derecho, con extremo de catéter en vena cava superior. Corazón de tamaño normal. No se observa derrame pericárdico. Pequeños nódulos hipodensos tiroideos bilaterales. No se observa adenopatías. Esqueleto torácico sin lesiones traumáticas o destructivas.

Impresión diagnóstica:
Sin evidencias de diseminación secundaria. Enfisema pulmonar moderado. Nódulos tiroideos.